Informe de TC de tórax
Descripción de hallazgos: Árbol traqueo-bronquial principal permeable. Pulmones sin imágenes de condensación, con pequeñas bandas atelectásicas subsegmentarias bibasales. Nódulo sólido de 6mm en segmento basal anteromedial del lóbulo inferior izquierdo (imagen 126). Nódulo de 4mm en segmento superior del LID. (Imagen 76) Pequeña imagen quística de 10mm en LM, adyacente a la cisura menor, inespecífica. Superficies pleurales y pericardio sin alteraciones. Corazón de tamaño normal. Grandes vasos mediastínicos de trayecto y calibre normales. Placas ateromatosas calcificadas aórticas y coronarias. El tronco de la arteria pulmonar mide 21mm de diámetro. No se observan linfonodos mediastínicos aumentados de tamaño. Signos de esófago - entero anastomosis. En escápula derecha y en cabeza humeral izquierda se identifican pequeñas imágenes nodulares escleróticas de 10 y 7mm respectivamente, ambas de aspecto no agresivo, impresionan corresponder a focos de enostosis.
Impresión: Nódulos pulmonares bilaterales de naturaleza indeterminada. Ateromatosis aortocoronaria.